Informe de TC de tórax
Descripción de hallazgos: Traquea y bronquios principales permeables. Se han resecado los nódulos del segmento anterior del lóbulo superior derecho y en el segmento superior del lóbulo inferior derecho. Bandas lineales en segmento anterior del lóbulo superior derecho y en el segmento superior del lóbulo inferior derecho de aspecto cicatricial. Aumento de tamaño del nódulo en segmento lateral del lóbulo inferior derecho el que actualmente mide 5 mm (antes 3.6 mm). Han aumentado de tamaño los nódulos en el segmento ápico posterior del lóbulo superior izquierdo, miden 9 mm (antes 7 mm) y 4 mm (antes 3 mm), este último con una calcificación nodular. Nódulo de 3 mm en el segmento anterior del lóbulo superior izquierdo, sin cambios. No se observan imágenes de condensación ni derrame pleural. Grandes vasos mediastínicos de trayecto y calibre normal. Algunas placas ateromatosas calcificadas en arco aórtico. Corazón de tamaño normal. Pericardio sin lesiones. No se observan linfonodos mediastínicos aumentados de tamaño. Gran hernia diafragmática posterior que contiene la totalidad del estómago, cuerpo y cola del páncreas, parte del colon transverso. Esqueleto sin lesiones óseas destructivas.
Impresión: Aumento de tamaño de nódulos pulmonares bilaterales. Cambios post quirúrgicos en lóbulo superior e inferior derecho. Gran hernia diafragmática conteniendo estómago, colon transverso y páncreas sin signos de complicación.